HALLAZGOS: Examen técnicamente adecuado, con buena opacificación de la arteria pulmonar y sus ramas. No se observan defectos de llene en el árbol arterial pulmonar compatibles con trombos. Tronco de la arteria pulmonar de 25 mm de diámetro. Corazón aumentado de tamaño, principalmente cámaras izquierdas. Relación VD/VI < 1. Aorta torácica de calibre normal con placas ateromatosas calcificadas. Calcificaciones de arterias coronarias. No se observan linfonodos mediastínicos aumentados de tamaño. Derrame pleural bilateral, moderado a derecha y leve a izquierda con atelectasia pasiva de segmentos pulmonares basales. Leve derrame pericárdico. Árbol traqueo-bronquial principal permeable. No se observan focos de condensación.
IMPRESIÓN: Examen sin evidencias de tromboembolismo pulmonar. Derrame pleural bilateral, moderado a derecha y leve a izquierda con atelectasia pasiva de segmentos pulmonares basales. Leve derrame pericárdico. Cardiomegalia. Ateromatosis cálcica aórtica y coronaria.